TC de tórax
Hallazgos: Vía aérea principal permeable. No se observa focos de condensación. Nódulo sólido pulmonar de 6 mm en el segmento anterior del lóbulo superior derecho. Pequeñas opacidades nodulares subpleurales derechas menores de 4 mm. No se observa derrame pleural. Grandes vasos mediastínicos de calibre conservado. Corazón de tamaño normal. Linfonodos mediastínicos de tamaño normal. Sonda enteral con extremo infradiafragmático. Pequeñas hernias diafragmáticas posteriores bilaterales con contenido adiposo.
Impresión: Nódulo pulmonar derecho de naturaleza indeterminada.